Informe de TC de tórax

Descripción de hallazgos:
Vía aérea principal permeable. Opacidades en vidrio esmerilado y leve engrosamiento septal periférico en los segmentos basales del lóbulo inferior derecho. Algunos nódulos pulmonares bilaterales de hasta 4 mm. Opacidades nodulares alargadas de hasta 6 mm en el segmento apicoposterior de lóbulo superior izquierdo (imagen 47). No se observa derrame pleural. Grandes vasos mediastínicos permeables y de calibre conservado. Aumento de tamaño del VD. Calcificaciones en arterias coronarias. Linfonodos mediastínicos de tamaño normal. Área de tejido adiposo delimitada de aproximadamente 39 x 22 mm en el tejido adiposo mediastínico posterior paraaórtico izquierdo, inespecífica, puede corresponder a foco de necrosis grasa. Lesiones escleróticas difusas en cuerpos vertebrales y arcos costales bilaterales. Severos cambios degenerativos en columna lumbar.

Impresión diagnóstica:
Compromiso esclerótico óseo difuso compatible con compromiso secundario prostático. Nódulos pulmonares bilaterales de naturaleza indeterminada. Dilatación ventricular derecha. Ateromatosis coronaria. Signos de enfermedad pulmonar intersticial en el lóbulo inferior derecho.